Tomografía computada de tórax
Hallazgos: Árbol traqueo-bronquial principal permeable. Prácticamente se ha resuelto la totalidad de los focos de condensación múltiples persistiendo solo escasos nódulos pulmonares mixtos con componente predominante en vidrio esmerilado en el segmento anterior del lóbulo superior derecho y en lóbulo medio. Respecto al estudio previo ha aparecido una pequeña opacidad focal nodular marginada por vidrio esmerilado en el segmento anterior de lóbulo superior izquierdo, la cual es similar a las residuales descritas. Mide 9 mm, no estaba presente en estudio anterior ni tampoco eran visibles focos de condensación en este segmento. Pudieran corresponder también a una opacidad focal residual, de distinta temporalidad dado su similitud con respecto a las otras lesiones. No se observa derrame pleural. Corazón de tamaño normal. Leve derrame pericárdico. Leve dilatación de la arteria pulmonar, mide 31 mm. Finas placas ateromatosas calcificadas en aorta descendente. No se observan adenopatías mediastínicas. Esqueleto torácico sin lesiones traumáticas ni destructivas. Resto del estudio sin cambios.
Impresión: Resolución de los focos de condensación multifocales, persistiendo escasas opacidades nodulares mixtas de aspecto residual. Leve derrame pericárdico. Leve dilatación de la arteria pulmonar. Mínima ateromatosis aórtica.